DESCRIPCIÓN DE HALLAZGOS: Defecto de llene hipodenso periférico con disminución del tamaño de los vasos sugerentes de TEP crónico en ramas de la arteria pulmonar para el lóbulo superior, medio e inferior derechos y segmentarias para el segmento anterior del lóbulo superior izquierdo y segmento superior del lóbulo inferior izquierdo. Fino defecto de llene central en arteria pulmonar para el segmento lingular, en continuidad con trombo crónico proximal. Tronco de la arteria pulmonar de 28 mm de diámetro. Cámaras cardiacas de tamaño conservado, con relación VD/VI < 1. Grandes vasos mediastínicos sin alteraciones. Dilatación de arterias bronquiales hasta 3 mm. No se observan linfonodos mediastínicos aumentados de tamaño. Superficies pleurales y pericardio sin alteraciones. Árbol traqueo-bronquial principal permeable. Patrón de atenuación en mosaico en ambos lóbulos inferiores y língula. Tenues opacidades peribroncovasculares de lóbulos inferiores. Esqueleto torácico sin lesiones traumáticas ni infiltrativas evidentes.
IMPRESIÓN DIAGNÓSTICA: Signos de tromboembolismo pulmonar crónico bilateral asociado a dilatación de arterias bronquiales y patrón de atenuación en mosaico. El defecto de llene central lingular impresiona estar en contexto del tromboembolismo crónico, impresionando menos posible que corresponda a TEP agudo. Las tenues opacidades parenquimatosas pueden estar en contexto del TEP crónico, sin embargo, dado el antecedente de hemoptisis se sugiere controlar.